TC DE TÓRAX

HALLAZGOS:
Árbol traqueobronquial principal permeable. Bandas atelectásicas subsegmentarias bibasales. Parénquima pulmonar sin imágenes de condensación ni nódulos sospechosos. Superficies pleurales y pericardio sin alteraciones. Corazón de tamaño normal. El ensanchamiento mediastínico superior derecho corresponde a tortuosidad del tronco braquiocefálico y arteria subclavia derecha. Ateromatosis parcialmente calcificada de la aorta. Como variante anatómica se observa origen común del tronco braquiocefálico y la carótida común izquierda. No se observa linfonodos mediastínicos aumentados de tamaño. No se aprecia lesiones óseas traumáticas ni destructivas. Quiste renal derecho de 38 mm. Pequeña imagen hipodensa en el segmento III que puede corresponder a un quiste. Disminución de la amplitud de la articulación glenohumeral derecha.

IMPRESIÓN:
Examen sin hallazgos patológicos.